Informe de TC de tórax
Antecedentes: Obs cáncer de vesícula, estudio de etapificación.
Hallazgos: Vía aérea principal permeable. No se observa focos de condensación. Bandas atelectásicas en lóbulo medio y lóbulos inferiores. Dos pequeños nódulos de 3 mm en los segmentos lateral del lóbulo medio (imágenes 145 y 167). Opacidad nodular en el segmento apicoposterior de lóbulo superior izquierdo (imagen 77) de 7 mm. Pequeños nódulos calcificados bilaterales, benignos. No se observa derrame pleural. Grandes vasos mediastínicos de calibre conservado. Calcificaciones parietales aórticas. Corazón con aumento de tamaño en aurícula izquierda. No se observa derrame pericárdico. Linfonodos mediastínicos de tamaño normal. Esqueleto torácico y sin lesiones destructivas.
Impresión: Pequeños nódulos pulmonares de naturaleza indeterminada. Ateromatosis aórtica.